TC DE TÓRAX

HALLAZGOS:
Artefacto de movimiento respiratorio e hipoinsuflación que limita la evaluación del examen. Tráquea y bronquios principales permeables. Opacidades en vidrio esmerilado de distribución predominante peribroncovascular en pulmón derecho, algo mayores en lóbulos superior y medio, y menos evidente en el lóbulo inferior. Atelectasias subsegmentarias en lóbulos inferiores. No se observan nódulos pulmonares sospechosos. Pericardio sin alteraciones. No se identifica derrame pleural. Grandes vasos mediastínicos de trayecto y calibre conservado. Ateromatosis calcificada aórtica y de vasos supraaórticos. Corazón de tamaño normal. Calcificación en plano valvular aórtico y de vasos coronarios izquierdos. No se observan linfonodos mediastínicos mayores de 10 mm. Linfonodos calcificados hiliares izquierdas, subaórtico y subcarinales. Esqueleto torácico sin lesiones óseas traumáticas ni destructivas evidentes. Cambios degenerativos en columna dorsal. Hernia hiatal por deslizamiento. Calcificaciones en tejido mamario bilateral.

IMPRESIÓN:
Las opacidades en vidrio esmerilado en campo pulmonar derecho pueden traducir compromiso inflamatorio - Infeccioso. Ateromatosis calcificada aortocoronaria y de vasos supraaórticos. Hernia hiatal.